TC DE TÓRAX
DESCRIPCIÓN DE HALLAZGOS: Vía aérea principal permeable. No se observa focos de condensación. Nódulo pulmonar sólido de 8 mm con calcificación central en el segmento basal anterior del lóbulo inferior derecho, benigno. No se observa nódulos de carácter sospechoso. Leve disminución de volumen del lóbulo inferior derecho. No se observa derrame pleural. Grandes vasos mediastínicos de calibre normal. Calcificaciones parietales aórticas y en el origen de los troncos supraaórticos, sin compromiso de la aorta ascendente. Corazón de tamaño conservado, extensas calcificaciones en arterias coronarias. No se observa derrame pericárdico. Tampoco se identificaron adenopatías. Distancia mínima del pericardio con la tabla interna del esternón de 4 mm, medido a nivel del cuerpo distal. Sin lesiones óseas de carácter agresivo. Cambios degenerativos acromioclaviculares derechos y calcificaciones perihumerales derechas.
IMPRESIÓN: Ateromatosis aortocoronaria.